TC de tórax

Hallazgos:
Vía aérea principal permeable. Engrosamiento leve de las paredes bronquiales del LII. No se observan focos de condensación ni nódulos pulmonares sospechosos. Pequeña opacidad en vidrio esmerilado periférica en el segmento posterior del LSD, inespecífica. Tenue patrón de atenuación en mosaico pulmonar bilateral, destacando menor densidad del parénquima pulmonar del LII, con menor número de estructuras vasculares. No se observa derrame pleural. Grandes vasos mediastínicos permeables. Aumento de calibre del tronco arterial pulmonar hasta 32 mm. Corazón de tamaño normal. Linfonodos cervicales inferiores izquierdos, retroperitoneales y mediastínicos prevasculares, paratraqueales superiores e inferiores bilaterales, subaórticos, subcarinales, retrotraqueales, periesofágicos, mamarios internos derechos y paracardíacos derechos aumentados de tamaño hasta 19 mm en el eje menor en la región subcarinal. Linfonodos hiliares bilaterales de hasta 8 mm. No se observa adenopatías axilares. Esqueleto torácico sin lesiones destructivas. Contenido heterogéneo en el lumen vesicular, que pudiera ser mejor caracterizado con ultrasonido.

Impresión diagnóstica:
Adenopatías cervicales inferiores izquierdas, mediastínicas, retroperitoneales e hiliares bilaterales. Entre los diagnósticos diferenciales considerar sarcoidosis y síndrome linfoproliferativo. Aumento de calibre del tronco de la arteria pulmonar que puede estar en contexto de hipertensión pulmonar. Signos sugerentes de bronquiolitis constrictiva del LII.